Tomografía computada de tórax
Hallazgos: Acentuado artefacto de movimiento respiratorio, especialmente en las bases pulmonares, que disminuye la calidad imagen. Buena opacificación de la arteria pulmonar y sus ramas Principales, aunque insuficiente opacificación del lecho pulmonar distal. En estas condiciones, no se observa trombos de aspecto agudo ni crónico. Tronco de la arteria pulmonar de 52 mm de diámetro. Aumento de calibre difuso bilateral de las ramas pulmonares con amputación brusca hacia distal. Corazón de tamaño aumentado secundario a dilatación de cavidades derechas. Aumento de grosor de la pared del VD hasta 7 mm. Reflujo venoso hacia seno coronario y vena cava superior hasta el nivel de las arterias renales, con dilatación de la misma y de las venas hepáticas. Prótesis del anillo de la válvula tricúspide. No se observa signos pulmonares o cardíacos de estenosis de venas pulmonares ni evidencia de drenaje venoso pulmonar anómalo. No se observa linfonodos mediastínicos aumentados de tamaño. Superficies pleurales y pericardio sin alteraciones. Árbol traqueo-bronquial principal permeable. Pulmones adecuadamente insuflados, sin imágenes de condensación ni nódulos sospechosos. Esqueleto torácico sin lesiones. Alambres de esternotomía continuos.
Impresión diagnóstica: Signos de hipertensión pulmonar.